Tomografía computada de tórax
Descripción de hallazgos: Vía aérea principal permeable. Traqueostomía bien posicionada. Ha disminuido el derrame pleural izquierdo, siendo de cuantía moderada, no presenta signos de complicación. Persiste leve derrame pleural derecho, con engrosamiento y realce de las hojas pleurales y algunas burbujas de gas en su espesor en la región basal, de similar cuantía, pero se ha resuelto el lóculo de gas del lóbulo superior. Se han retirado los tubos de drenaje pleurales derechos. Corazón y vasos del mediastino sin variaciones. No se observa colecciones mediastínicas. Catéter central derecho, sonda enteral y drenajes subxifoideos sin cambios de posición. Fracturas costales anteriores derechas también sin cambios. Resto del estudio sin variaciones significativas.